Tomografía computada de tórax

Descripción de hallazgos:
Artefacto de movimiento respiratorio, que degrada la calidad de la imagen. Vía aérea principal permeable. No se observa focos de condensación. Atelectasia parcial basal izquierda. Algunos nódulos pulmonares en el lóbulo superior derecho, lóbulo medio, segmentos basal lateral del lóbulo inferior izquierdo y basal posterior del lóbulo inferior derecho, el de mayor tamaño de 5 mm. Leve derrame pleural izquierdo, con densidad de líquido. Aumento de calibre del tronco de la arteria pulmonar hasta 32 mm. Calcificaciones parietales aórticas. Corazón de tamaño conservado. Calcificaciones coronarias. Linfonodos mediastínicos de tamaño normal. Nódulo tiroideo derecho parcialmente calcificado de 14 mm. Esqueleto torácico sin lesiones destructivas.

Impresión:
Pequeños nódulos pulmonares bilaterales de naturaleza indeterminada. Leve derrame pleural izquierdo. Aumento de calibre del tronco de la arteria pulmonar. Ateromatosis cálcica aorto-coronaria. Nódulo tiroideo derecho.